Informe de TC de tórax
Hallazgos: Árbol traqueo-bronquial principal permeable. Pulmones hipoinsuflados. Aumento de la atenuación del parénquima pulmonar con patrón en mosaico y áreas de atrapamiento aéreo. En los cortes en decubito prono algunas zonas de atenuación en vidrio esmerilado revierten y otras persisten, lo que sugiere la presencia de una enfermedad del paréquima pulmonar. Pequeños nódulos pulmonares de 5 mm en LM (IMG 60) y 3,5 mm en segmento anterior del LSI (IMG 46). Superficies pleurales y pericardio sin alteraciones. Corazón de tamaño aumentado de tamaño. . Aorta alongada, con calcificaciones parietales en arco aórtico, aorta abdominal, troncos supraaorticos y coronarias. El tronco de la arteria pulmonar mide 32 mm. Resto de grandes vasos mediastínicos de trayecto y calibre normales. Linfonodos mediastinicos paratraqueales y aortopulmonares, de hasta 8 mm. Cambios degenerativos en columna dorsal. Aumento de tamaño difuso de la glándula tiroides.
Impresión: Enfermedad pulmonar difusa con patrón de atenuación en vidrio esmerilado y zonas de atrapamiento ¿neumonitis por hipersensibilidad? Pequeños nódulos pulmonares de hasta 5 mm, de naturaleza indeterminada. Ateromatosis cálcica aorto-coronaria. Cardiomegalia. Bocio difuso.